Hallazgos:
Examen técnicamente adecuado, con buena opacificación de la arteria pulmonar y sus ramas. Defectos de llene de ramas segmentarias de los segmentos anterior del lóbulo superior, basal posterior y basal medial de la arteria pulmonar derecha, y basal anteromedial del lóbulo inferior izquierdo, compatibles con trombos. Tronco de la arteria pulmonar de 18 mm de diámetro. Cámaras cardiacas de tamaño conservado, con relación VD/VI < 1. Grandes vasos mediastínicos sin alteraciones. No se observan linfonodos mediastínicos aumentados de tamaño. Árbol traqueo-bronquial principal permeable. Atelectasia completa del lóbulo superior izquierdo, con atrofia de este lóbulo. No se observan imágenes de condensación. Dos nódulos calcificados en el pulmón izquierdo. Superficies pleurales y pericardio sin alteraciones. Esqueleto torácico sin lesiones traumáticas ni infiltrativas evidentes.

Impresión:
Tromboembolismo pulmonar de ramas segmentarias de ambas arterias pulmonares, de aspecto agudo. No se observan signos de sobrecarga ventricular derecha. Atelectasia completa del lóbulo superior izquierdo con atrofia.